Tomografía computada de tórax
Hallazgos: La lesión que se controla en el lóbulo superior izquierdo, ha disminuido significativamente de tamaño y actualmente se ve representada sólo por una opacidad lineal retráctil con algunas bronquiectasias por tracción en su vecindad. No se observa áreas de consolidación, ni cavitación actuales. Enfisema pulmonar leve bilateral, sin variación. Persiste una banda parenquimatosa retráctil en el vértice derecho, sin variación. Nódulo pulmonar, de aproximadamente 4 mm. subpleural en segmento lateral del lóbulo medio, estable. No hay adenopatías mediastínicas, corazón y vasos del mediastino de calibre y trayecto normales. No hay alteraciones de la estructura ósea torácica. Glándulas suprarrenales normales. Las imágenes del abdomen superior muestran un pequeño cálculo en el riñón derecho así como una imagen de un pequeño aneurisma de la arteria renal derecha parcialmente calcificado.
Impresión: Control de neumonía cavitada-absceso pulmonar del lóbulo superior izquierdo, con reabsorción completa de dicha lesión. Pequeño nódulo pulmonar del lóbulo medio, estable.